Tomografía computada de tórax
Hallazgos: Árbol traqueo bronquial principal permeable. Pulmones de volumen y estructura normales sin nódulos o masas. Corazón y vasos del mediastino de calibre conservado, calcificaciones en arterias coronarias. Pericardio levemente engrosado hacia anterior, sin derrame. Superficies pleurales normales. No hay adenopatías o masas mediastínicas. Cambios post quirúrgicos de resección del segmento inferior del esternón, sin evidencian de recidiva local.
Impresión diagnóstica: Estudio sin evidencia de recidiva o diseminación torácica de primario conocido.